Hallazgos: Árbol traqueo-bronquial principal permeable. Engrosamiento bronquial difuso. Pulmones sin imágenes de condensación. Enfisema paraseptal leve. Nódulo pulmonar solido en el segmento anterior del lóbulo superior derecho, lobulado, de bordes lisos, mide 13 mm en su eje mayor, con una pequeña calcificación central. Tenue patrón en mosaico pulmonar bilateral de predominio en lóbulos superiores. Superficies pleurales y pericardio sin alteraciones. No se observa derrame pleural. Corazón de tamaño normal. Calcificaciones coronarias. Grandes vasos mediastínicos de trayecto y calibre normales. Ateromatosis cálcica aortica. No se observan linfonodos mediastínicos aumentados de tamaño. Esqueleto torácico sin lesiones traumáticas ni infiltrativas evidentes.
Impresión: Nódulo pulmonar en el lóbulo superior derecho de naturaleza indeterminada. Enfisema pulmonar. Ateromatosis cálcica aortica y coronaria.